INFORME DE TC DE TÓRAX
DESCRIPCIÓN DE HALLAZGOS: Vía aérea principal permeable, con secreciones en el lumen de la tráquea y bronquio fuente izquierdo. El compromiso alveolar multifocal ha disminuido, persistiendo algunas tenues opacidades en vidrio esmerilado en el lóbulo superior derecho y leve engrosamiento septal de los lóbulos superiores. Atelectasias en el lóbulo inferior izquierdo. Nódulo de 4 mm en el segmento basal lateral del lóbulo inferior izquierdo, sin cambios. Vasos del mediastino sin cambios. Corazón de tamaño normal. Calcificaciones coronarias. Linfonodos mediastínicos de tamaño conservado. Hernia hiatal con fondo gástrico ascendido al tórax y varices perigástricas. Ha desaparecido el derrame pleural. Sonda enteral avanzada a abdomen. Esqueleto torácico sin lesiones destructivas.
IMPRESIÓN DIAGNÓSTICA: Significativa regresión de compromiso pulmonar multifocal. Mínimo edema intersticial. Resolución del derrame pleural. Resto sin cambios significativos.